Tomografía computada de tórax

Antecedentes clínicos:
Enfermedad tiroidea.

Descripción de hallazgos:
Tráquea y bronquios permeables. Leve engrosamiento de paredes bronquiales. Parénquima sin focos de condensación o nódulos mayores de 5 mm. Pleura normal. Aorta de trayecto y calibre conservado. Placas de ateroma principalmente en el cayado y aorta descendente. Calcificaciones en arterias coronarias. Arteria pulmonar de calibre normal, mide 29 mm. Defecto de llene en el territorio vascular pulmonar en el polo lóbulo medio, lóbulo inferior segmento anterior del lóbulo superior, mide 8 y aparentemente arterias para segmentos basales izquierdos compatible con trombos. Corazón de tamaño normal. Linfonodos hiliares y mediastínicos normales. Esófago sin alteraciones. Estructura ósea: cambios degenerativos de columna dorsal. Pared torácica sin hallazgos. Nódulo tiroideo izquierdo. Abdomen: Sin hallazgos.

Impresión:
Signos de tromboembolismo pulmonar. Aterosclerosis aórtica y coronaria. Nódulo tiroideo izquierdo.